Informe de TC de tórax
Antecedentes clínicos pénfigo pulgar. Observación neoplasia oculta. Hallazgos. Tráquea y bronquios de calibre normal, permeables. Atelectasias subsegmentarias en lóbulo medio, língula y lóbulo inferior derecho. No se identifican áreas de condensación ni lesiones nodulares pulmonares. Leve enfisema pulmonar centrolobulillar y paraseptal. No se observa derrame pleural. Corazón de tamaño normal. Arteria pulmonar de calibre normal. Aorta de calibre trayecto normales, con pequeñas placas de ateroma parcialmente calcificadas en el cayado. Tronco vasculares supraaórticos calibres normales. No se identifican adenopatías en mediastino. No se observan lesiones óseas.
Impresión diagnóstica: Leve enfisema pulmonar. Ateromatosis aortica.